Descripción de hallazgos:
Árbol traqueo-bronquial principal permeable. Nódulo sólido de 5 mm de diámetro en el segmento basal lateral del LII, el cual no presenta cambios respecto a estudio previo (imagen 231). No se observa otros nódulos mayores a 4 mm. No se identifico focos de condensación. Superficies pleurales y pericardio sin alteraciones. Corazón de tamaño normal. Aorta y arteria pulmonar de trayecto y calibre normales. No se observa linfonodos mediastínicos aumentados de tamaño. Esqueleto torácico sin lesiones traumáticas ni infiltrativas evidentes. Disminución difusa de la densidad hepática, compatible con esteatosis. Imagen nodular de 28 mm adyacente al hilio renal izquierdo, con densidad de líquido, pudiera corresponder a quiste. Pequeña hernia hiatal por deslizamiento.

Impresión diagnóstica:
Nódulo pulmonar del lóbulo inferior izquierdo, estable en tamaño. Pequeña hernia hiatal.